Hallazgos:
Vía aérea principal permeable. Pequeñas opacidades de relleno alveolar en la periferia del lóbulo inferior derecho. Enfisema pulmonar centrolobulillar y paraseptal bilateral mayor en los lóbulos superiores. Opacidades reticulares pulmonares bilaterales de predominio cortical, asociadas a extensa panalización, de predominio en lóbulos inferiores, algo mayor a izquierda. No se observa derrame pleural ni neumotórax. Grandes vasos mediastínicos de calibre normal. Calcificaciones parietales aórticas y en troncos supraaórticos, los que se encuentran elongados. Corazón de tamaño normal. Calcificaciones en arterias coronarias. Linfonodos mediastínicos levemente aumentados de tamaño hasta 11 mm. Pequeña hernia hiatal por deslizamiento.

Impresión:
Moderado enfisema pulmonar asociado a fibrosis con patrón UIP. Ateromatosis cálcica aórtica, de troncos supraaórticos y de arterias coronarias. Pequeña hernia hiatal por deslizamiento.